Tomografía computada de tórax
Hallazgos: Árbol traqueo-bronquial principal permeable. No se observan focos de condensación. No se observan nódulos sospechosos. Pequeña imagen de impactación mucosa en el segmento apical del lóbulo superior derecho (imagen 73). Granuloma calcificado basal izquierdo y otro apical izquierdo (imágenes 65 y 255 respectivamente). Superficies pleurales y pericardio sin alteraciones. Corazón de tamaño normal. Grandes vasos mediastínicos de trayecto y calibre normales. Escasas placas ateromatosas calcificadas en la aorta. No se observan linfonodos mediastínicos aumentados de tamaño. Adenopatías axilares derechas de hasta 13 mm en su eje menor. Esqueleto torácico sin lesiones traumáticas ni destructivas. Moderados cambios degenerativos multisegmentarios. Incidentalmente en segmentos visibles del abdomen se observa un cálculo calcificado en la vesícula biliar y divertículos colónicos sin signos de complicación.
Impresión: Examen sin evidencia diseminación de primario conocido en el tórax. Adenopatías axilares derechas, indeterminadas. Mínima ateromatosis aórtica. Colecistolitiasis. Diverticulosis colónica.